INFORME DE TC DE TÓRAX
HALLAZGOS: Árbol tráqueo bronquial principal permeable. No se observa foco de condensación. Pequeños nódulos pulmonares menores de 4mm. en el segmento superior del lóbulo superior derecho (imagen 137) en la língula (imagen 139) y en el lateral del lóbulo inferior izquierdo (imagen 184), sin cambios respecto a estudio previo. Pequeños engrosamientos pleurales derechos hacia posterior, inespecíficos. Corazón de tamaño normal. Calcificaciones de arterias coronarias. No se identifican linfonodos mediastínicos mayores a 10 mm. Grandes vasos mediastínicos de calibre y trayecto conservados. Ateromatosis cálcica aórtica. Las adenopatías paracardíacas derechas de menor tamaño, la mayor actualmente mide 16 x 10 mm. No se identifica lesiones óseas traumáticas ni destructivas. Nódulos tiroideos sin cambios. Reservorio de quimioterapia pectoral derecho, con catéter con extremo distal en VCS.
IMPRESIÓN: Nódulos pulmonares de naturaleza indeterminada sin cambios. Adenopatías paracardíacas derechas de menor tamaño. Pequeños engrosamientos pleurales nodulares derechos inespecíficos. Ateromatosis aorto-coronaria.